TC de tórax

Descripción de hallazgos:
En el parénquima pulmonar persiste el compromiso visualizado en estudio previo de similar distribución, observándose que en este control es más bien retículo nodular y no tan extenso el vidrio esmerilado como lo visible en estudio anterior. En los lóbulos inferiores este patrón ha variado desde el vidrio esmerilado a opacidades lineales y de condensación de distribución periférica y también peribronquial. Se visualizan nódulos en ambos campos pulmonares, de límites mal definidos. No se observa la aparición de quistes, masas ni derrame pleural. Grandes vasos de configuración y calibre conservado. Linfonodos mediastínicos levemente aumentados de tamaño. Corazón de tamaño normal. Leve derrame pericárdico que no estaba presente en estudio anterior. Glándulas suprarrenales normales. Linfonodos axilares aumentados de tamaño.

Impresión diagnóstica:
Las alteraciones visibles en el parénquima pulmonar son compatibles con infección por germen oportunista e impresiona corresponder a la evolución del patrón de alteración visible en estudio previo. Leve derrame pericardico.